Tomografía computada de tórax
Hallazgos: Árbol traqueo-bronquial principal permeable. Traqueocele posterolateral derecho de 17 mm cefalocaudal, sin signos de complicación. Pulmones adecuadamente insuflados, sin imágenes de condensación. Persiste el tenue vidrio esmerilado y bandas parenquimatosas adyacentes a los cambios osteofíticos en el segmento basal medial del lóbulo inferior derecho, sin variación significativa. El nódulo de 3 mm del lóbulo medio, no muestra cambios (imagen 151). No han aparecido nuevos nódulos pulmonares. No se observa derrame pleural ni pericárdico. Corazón de tamaño normal. Grandes vasos mediastínicos de trayecto y calibre normales, con algunas placas ateroma calcificadas en arco y aorta descendente. Como variante anatómica la arteria vertebral izquierda se origina del arco aórtico. No se observan linfonodos mediastínicos aumentados de tamaño. Nódulo tiroideo de 7 mm, sin cambios. Esqueleto torácico sin lesiones traumáticas ni destructivas evidentes. Reservorio quimioterapia región pectoral izquierda, con extremo distal del catéter en vena cava superior.
Impresión: Pequeño nódulo en lóbulo medio, estable. Ateromatosis aórtica. Estudio torácico sin variaciones significativas respecto del control previo.